TOMOGRAFÍA COMPUTADA DE TÓRAX

HALLAZGOS:
Traquea y bronquios principales permeables. En el segmento apicoposterior del lóbulo superior izquierdo, se identifica un nódulo redondeado, con áreas en vidrio esmerilado, de bordes lobulados bien delimitados y algunas espiculaciones, con broncograma aéreo y que mide 24 x 24 x 35 mm en los ejes transverso, anteroposterior y longitudinal respectivamente, sin cambios respecto del estudio previo. Nódulo subpleural derecho de 5 mm en relación a la cisura menor (IM 70 / SE2). Nódulo de 5 mm basal anteromedial izquierdo (IM 108 / SE2). Superficies pleurales lisas. Corazón de tamaño normal. Pericardio sin alteraciones. Grandes vasos mediastínicos de calibre normal. El tronco de la arteria pulmonar mide 24 mm. Linfonodos paratraqueales inferiores derechos, subaórticos y paraaórticos aumentados de tamaño, que miden hasta 10 mm. Esqueleto óseo sin lesiones destructivas.

IMPRESIÓN:
Masa pulmonar en el segmento apicoposterior del lóbulo superior izquierdo, persistente desde Julio del presente año, de aspecto tomográfico sospechoso de una lesión neoplásica. Adenopatías mediastínicas, inespecíficas. Pequeños nódulos pulmonares de naturaleza indeterminada.